TOMOGRAFÍA COMPUTADA DE TÓRAX
HALLAZGOS: Árbol traqueobronquial principal permeable. Pulmones sin focos de condensación ni nódulos pulmonares sospechosos. Superficies pleurales y pericardio sin alteraciones. Corazón de tamaño normal. Grandes vasos mediastínicos de trayecto y calibre normales. No se observan linfonodos mediastínicos aumentados de tamaño. Imagen esclerótica del pedículo derecho del cuerpo vertebral de T10, sin cambios respecto al estudio previo. Resto del esqueleto torácico sin lesiones traumáticas ni destructivas. Reservorio de quimioterapia en pared torácica supraclavicular derecha con extremo distal en unión cavo atrial.
IMPRESIÓN: Estudio sin evidencia de diseminación torácica de primario conocido. Resto del estudio sin cambios.